Hallazgos: Vía aérea principal permeable. Opacidades en vidrio esmerilado pulmonares bilaterales, de predominio periférico y basal, sin bronquiolectasias por tracción ni áreas de panal. Dos nódulos pulmonares de 5 y 7 mm en el segmento anterior del lóbulo superior derecho. Nódulo de 4 mm en el segmento superior del lóbulo inferior izquierdo. No se observa derrame pleural. Grandes vasos mediastínicos de calibre conservado, con algunas placas de ateroma parietales parcialmente calcificadas aórticas. Corazón de tamaño normal. Calcificaciones en arterias coronarias. Linfonodos mediastínicos paratraqueales superiores e inferiores bilaterales, prevasculares, subcarinales y periesofágicos y periaórticos de hasta 12 mm en la región subcarinal, algunos con pequeñas calcificaciones.
Impresión diagnóstica: Signos de enfermedad pulmonar difusa sin fibrosis, con predominio de vidrio esmerilado bibasal. Considerar entre las posibilidades diagnósticas neumonia intersticial no especifica (NSIP) ¿toxicidad a fármacos? Nódulos pulmonares de naturaleza indeterminada. Linfonodos mediastínicos bilaterales levemente aumentados de tamaño. Ateromatosis cálcica aórtica y de arterias coronarias.